Informe de TC de tórax

Descripción de hallazgos:
Tráquea y bronquios principales permeables. No se observa focos de condensación pulmonar. Similar tamaño de los nódulos pulmonares en el segmento anterior del lóbulo superior derecho (Imagen 85), superior del lóbulo inferior izquierdo (127) y en el segmento basal anteromedial del lóbulo inferior izquierdo (Imagen 210), miden hasta 4 mm. No han aparecido otros nódulos. Trazas de enfisema pulmonar centrolobulillar. Pequeña opacidad focal en vidrio esmerilado basal posterior izquierda, de aspecto inespecífico. Pleura y pericardio sin alteraciones Grandes vasos mediastínicos de calibre y trayecto normales. Placas de ateroma parcialmente calcificadas parietales aórticas. Corazón de tamaño normal. No se observan linfonodos mediastínicos ni hiliares aumentadas de tamaño. No se identifica lesiones óseas de aspecto agresivo. Leve acuñamiento anterior del cuerpo vertebral T3. Muy pequeños nódulos hipodensos tiroideos. Nódulos hipodensos hepáticos en el segmento IV, de aspecto quístico.

Impresión:
Pequeños nódulos pulmonares de naturaleza indeterminada, sin cambios. Ateromatosis aórtica.